TC de tórax
Hallazgos: Vía aérea central permeable. No se observan focos de condensación. Se ha resuelto el nódulo basal derecho. No han aparecido otros nódulos. Superficies pleurales sin alteraciones. Corazón de tamaño normal. No se observa derrame pericárdico. Calcificaciones coronarias. Grandes vasos mediastínicos de calibre y trayecto normales. No se observa adenopatías mediastínicas, hiliares ni axilares. Nódulo hipodenso con pequeñas calcificaciones en su espesor del lóbulo tiroideo derecho de 8 mm, y otro pequeño nódulo hipodenso de 5 mm en el lóbulo tiroideo izquierdo, ambos sin cambios significativos respecto estudio previo. Lesión de estirpe lipomatosa en espesor de músculo serrato anterior derecho, sin cambios. No se observa lesiones óseas destructivas.
Impresión: Resolución del nódulo pulmonar basal derecha. Nódulos tiroideos bilaterales.